INFORME DE TC DE TÓRAX
DESCRIPCIÓN DE HALLAZGOS: Vía aérea principal permeable. No se observa focos de condensación ni nódulos pulmonares sospechosos. No se observa derrame pleural. Grandes vasos mediastínicos permeables y de calibre conservado. Catéter yugular derecho con extremo distal en aurícula derecha. Corazón de tamaño levemente aumentado. No se observa derrame pericárdico. Linfonodos mediastínicos de tamaño normal. Esqueleto torácico sin lesiones destructivas. Alteración de la densidad ósea, posiblemente en contexto de enfermedad renal crónica.